Tomografía computada de tórax

Hallazgos:
Árbol traqueo-bronquial principal permeable. No se observa focos de condensación. Múltiples nódulos y micronódulos bilaterales, de distribución perilinfática, con predominio en lóbulos superiores y segmentos superiores de lóbulos inferiores. Superficies pleurales sin alteraciones, no se identifican placas pleurales ni imágenes de derrame. Corazón de tamaño normal, pericardio sin alteraciones. Algunas placas calcificadas en arterias coronarias. Grandes vasos mediastínicos de calibre conservado. Pequeñas placas calcificadas en origen de ambas arterias carótidas comunes y aorta descendente. Aumento de tamaño de linfonodos en grupos ganglionares paratraqueales superiores derechos, hiliares izquierdos y subcarinales, siendo esta última la de mayor tamaño, mide 19 mm de diámetro transverso. Los ganglios paratraqueales descritas son levemente hiperdensos. No se observan lesiones óseas de aparecido. Espondilosis dorsal multisegmentaria. Hallazgos: Enfermedad pulmonar compatible con silicosis. Leve ateromatosis aortocoronaria.